TC de tórax

Descripción de hallazgos:
Árbol traqueo bronquial principal permeable, con algunas secreciones espumosas a nivel traqueal. Pulmones regularmente insuflados. No se identifican focos de condensación. Nódulos de 2 mm en el segmento apico posterior del lóbulo superior izquierdo y en el segmento superior de la língula. (imagen 19 y 49). Banda atelectásica subsegmentaria basal derecha. Superficies pleurales sin alteraciones. Corazón de tamaño normal. pericardio sin alteraciones. Grandes vasos mediastínicos de trayecto y calibre conservado. No se observa linfonodos mediastínicos aumentados de tamaño. Esqueleto torácico sin alteraciones. Sonda enteral en el lumen esofágico. Nódulo hipodenso en el lóbulo tiroideo derecho de 6 mm. Reservorio de quimioterapia subcutáneo derecho, con extremo distal en vena cava superior.

Impresión diagnóstica:
Pequeños nódulos pulmonares izquierdos de naturaleza indeterminada. Nódulo tiroideo derecho.